TC de tórax

Descripción de hallazgos:
Árbol tráqueo-bronquial principal permeable. Imagen nodular a nivel del origen del bronquio fuente derecho de 2 mm Grandes vasos mediastínicos de trayecto normal. Arteria pulmonar mide 30 mm. Ateromatosis cálcica de aorta y troncos supraaórticos. Patrón reticular con opacidades en vidrio esmerilado bilaterales asociadas a bronquiectasias y bronquiolectasias por tracción, algo de panalización y tenues densidades nodulares centrolobulillares, de predominio periférico, sin claro gradiente céfalo-caudal. Respecto a estudio previo no se observan variaciones importantes en el compromiso visualizado. Nódulo sólido de 4 mm en segmento apical del lóbulo superior derecho, sin cambios respecto a examen previo. No se observa derrame pleural. Linfonodos hiliares y mediastínicos menores de 10 mm. Corazón de tamaño normal. Calcificación de arterias coronarias. Leve aumento de tamaño del lóbulo hepático izquierdo y aumento relativo del tamaño del lóbulo caudado. Calcificación hepática de 7 mm. Bazo aumentado de tamaño, mide 14 cm.

Impresión diagnóstica:
Signos de enfermedad pulmonar difusa con elementos de fibrosis, sin caracteres típicos de UIP, que no ha variado significativamente al comparar con examen previo. Ateromatosis aórtica y de arterias coronarias. Algunos signos que pueden estar en el contexto de daño hepático crónico. Leve esplenomegalia.